Informe de TC de tórax

Descripción de hallazgos:
Se logra adecuado contraste a nivel de arteria pulmonar y ramas segmentarias. No se observan defectos de llene sugerentes de trombos. Arteria pulmonar a nivel de la bifurcación de calibre en límite normal superior, mide 30 mm. Cámaras cardiacas aumentadas de tamaño, sin desviación de septo y con relación VD/VI menor a 1. Árbol tráqueo-bronquial principal permeable. No se observan imágenes de condensación. Áreas de hipoinsuflación bibasales. No se observa derrame pleural. Aorta de calibre normal, trayecto tortuoso y múltiples placas parietales. Linfonodos mediastínico aumentados de tamaño, hasta 12 mm de diámetro menor, en ubicación subcarinal y paratraqueal inferior derecha.

Impresión:
Adenopatías mediastíncas. Ateromatosis aortica.